TC DE TÓRAX

HALLAZGOS:
Tráquea y bronquios permeables. Traqueocele posterolateral derecho, en su porción torácica que mide 6 mm. Suturas en lóbulo medio y lóbulo inferior derecho, sin cambios. Alteración pulmonar caracterizada por patrón reticular periférico, mayor hacia las bases pulmonares, asociadas a bronquiectasias en los lóbulos medio y inferiores, que no ha progresado con respecto a estudio previo. Ya no se observa componente de vidrio esmerilado. Escaso atrapamiento aéreo difuso, sin cambios. No se observan focos de condensación, lesiones nodulares pulmonares ni derrame pleural. Corazón de tamaño conservado. Grandes vasos mediastínicos de calibre conservado. Placas de ateroma calcificadas en el arco aórtico y origen de la arteria subclavia izquierda. No se observan adenopatías mediastínicas. Cambios degenerativos de columna dorsal.

IMPRESIÓN DIAGNÓSTICA:
Enfermedad pulmonar intersticial bilateral conocida, sin progresión respecto a control previo. Ateromatosis aórtica y subclavia.